Informe de TC de tórax

Hallazgos:
Tráquea y bronquios principales permeables. No se identifican imágenes de condensación ni nódulos pulmonares sospechosos. Opacidad nodular subpleural menor de 4 mm en lóbulo inferior derecho (imagen 174), que puede corresponder a un linfonodo intrapulmonar. Fina banda atelectásica basal izquierda Superficie pleural y pericardio sin alteraciones. Grandes vasos mediastínicos de calibre y trayecto conservados. Corazón de tamaño normal. No se identifican linfonodos mediastínicos mayores 10 mm. Esqueleto torácico sin lesiones de aspecto infiltrativo ni destructivo evidentes. Imagen esclerótica de 5mm y de 1063 UH en escápula izquierda, que posiblemente por su densidad corresponde a un foco de enostosis. Imagen en relación al pezón izquierdo, con el aspecto de pezón umbilicado.

Impresión diagnóstica:
Examen sin hallazgos patológicos significativos. Imagen sugerente de pezón umbilicado unilateral izquierdo, hallazgo que se sugiere correlacionar con estudio de imágenes mamarias.